TC de tórax

Descripción de hallazgos:
By-pass gástrico complicado, colección periesofágica tratada, sospecha de nuevas colecciones. Se compara con tomografía del 30 de noviembre de 2015. Hallazgos. Vía aérea principal permeable. Derrame pleural bilateral leve a derecha y moderado a izquierda, de similar cuantía que en examen previo. Atelectasia parcial de los lóbulos inferiores, mayor a izquierda. No se observa neumotórax. Vasos del mediastino y corazón sin cambios. No se observa colecciones mediastínicas. Tubo de drenaje paraesofágico inferior izquierdo. Resto sin cambios significativos.